TC de tórax
Hallazgos: Traquea y bronquios permeables y de calibre normal. No se observan nódulos pulmonares. Superficies pleurales normales. Grandes vasos de configuración y calibre conservado. Corazón de tamaño normal. Linfonodos mediastínicos de tamaño normal y sin cambios. Nódulo tiroideo izquierdo.
Impresión: Examen sin evidencias de diseminación de su enfermedad de base.